TC de tórax
Descripción de hallazgos: Vía aérea principal permeable. No se observa focos de condensación ni nódulos mayores de 4 mm. Superficies pleurales lisas. No se observa derrame pleural. Grandes vasos mediastínicos de calibre conservado. Corazón de tamaño normal. Calcificaciones en arterias coronarias. Linfonodos mediastínicos e hiliares menores a 10 mm. Linfonodo para-cardíaco derecho de 5 mm. Imágenes focales hipodensas hepáticas múltiples de hasta 15 mm. Aumento de tamaño del cuerpo del páncreas. Disminución de altura de la plataforma superior del T9.
Impresión: Ateromatosis coronaria. Lesiones focales hepáticas de naturaleza indeterminada, pudieran corresponder a implantes secundarios.